TC de tórax
Hallazgos: Árbol tráqueo bronquial principal permeable. Leve engrosamiento de las paredes bronquiales, más marcado en los lóbulos medio e inferior derecho, con algunas áreas de impactación mucosa. Pequeñas bronquiolectasias en el lóbulo inferior izquierdo. Nódulo sólido de 6 mm en el segmento apicoposterior del LSI. Focos de relleno alveolar y en vidrio esmerilado peribroncovasculares en el LII, lóbulo medio y lóbulo inferior derecho, asociados a signos de disminución de volumen. Pequeña imagen quística de 11 mm en el segmento anterior del LSD. Moderado derrame pleural derecho con densidad de líquido y áreas convexas que sugieren loculación. Defectos de llene endoluminales centrales en las rama arteriales segmentarias apical y posterior del LSD, en este estudio no angiográfico. Grandes vasos mediastínicos de calibre y trayecto conservados, con placas de ateroma parietales aórticas y en arterias coronarias. Corazón de tamaño normal, con relación del VD/VI < 1. No se observa derrame pericárdico. Calcificaciones en plano valvular aórtico. Linfonodos paratraqueales superiores e inferiores bilaterales, prevasculares y prevertabrales menores a 10 mm. Hemangioma cuerpo vertebral T6. Nódulo hipodenso tiroideo derecho de 5 mm.
Impresión: Derrame pleural moderado derecho, con signos de loculación. Condensación peribroncovascular y atelectasia parcial en LID y lóbulo medio. Pequeños focos en vidrio esmerilado en LII. Tromboembolismo pulmonar segmentario del LSD de aspecto agudo, sin signos de sobrecarga ventricular. Nódulo pulmonar izquierdo de naturaleza indeterminada. Ateromatosis aortocoronaria.